TC DE TÓRAX

HALLAZGOS:
Árbol tráqueo-bronquial principal permeable. Persisten los nódulos y masas pulmonares bilaterales cavitados previamente descritos, varios con contenido denso en su interior. Han aparecido extensos focos de condensación peribroncovasculares en lóbulos superiores y lóbulo inferior derecho. Sutura y clips quirúrgicos en língula. Derrame pleural de moderada cuantía a derecha y leve a izquierda, este último de menor cuantía que en examen previo, aunque con contornos convexos. Linfonodos subcarinales y subaórticos aumentados de tamaño, miden hasta 53 y 24 mm respectivamente de diámetro mayor. Corazón de tamaño conservado. Grandes vasos mediastínicos de trayecto y calibre normales. Calcificaciones aortocoronarias. Catéter yugular interno izquierdo con extremo distal en vena mamaria interna izquierda. Enfisema de partes blandas de pared torácica, mayor a izquierda.

IMPRESIÓN DIAGNÓSTICA:
Focos de condensación bilaterales de reciente aparición y ocupación por contenido denso de las lesiones cavitadas previamente descritas, hallazgos que sugieren sobreinfección. Derrame pleural bilateral mayor a derecha y con algunos signos de loculación a izquierda. Adenopatías mediastínicas de mayor tamaño que en estudio previo. Enfisema de partes blandas del tórax según lo descrito.